Hallazgos:
Persistencia de la placa hipodensa endoluminal polipoidea adherida a la pared externa del cayado aórtico distal al origen de los vasos supra aórticos, móvil, no presenta cambios significativos al comparar con TC del 13/10. En TC de 07/08 en dicha localización sólo era visible una pequeña placa hipodensa de aspecto ateromatoso. La placa hipodensa en aorta descendente, de disposición excéntrica y con un corto segmento de morfología polipoidea, tampoco muestra cambios significativos. No se identifican cambios inflamatorios del tejido periaórtico. Raíz aórtica de morfología tricúspide, presenta leve dilatación de la porción sinusal que alcanza un calibre máximo de 44 mm. Los restantes segmentos de la aorta torácica son calibre y trayecto conservados segmentos. El anillo valvular aórtico mide 20 x 28 mm, la unión sino tubular 30 mm, aorta ascendente proximal 31mm, istmo 23mm y aorta descendente 22mm. Los troncos supraaórticos presenta secuencia de origen convencional, y son permeables y sin alteraciones parietales en los segmentos visibles. Tronco de la arteria pulmonar de 28 mm de diámetro. Corazón de tamaño normal. Calificación en arteria coronaria derecha. No se observan adenopatías mediastínicas. Pericardio sin alteraciones. No se observa derrame pleural. Árbol traqueo-bronquial principal permeable. Pulmones adecuadamente insuflados, sin imágenes de condensación ni nódulos mayores de 5 mm. Leve enfisema centroacinar, de predominio en lóbulos superiores. Esqueleto torácico sin lesiones destructivas ni infiltrativas evidentes. Signos tomográficos sugerentes de anemia.

Impresión:
Placas con componente polipoideo móvil endoluminal en cayado y aorta descendente, no presentes en examen de agosto de 2017, lo que sugiere accidente de placa, con trombos intra aórticos. En particular no se observan cambios significativos con respecto a la tomografía del 13/10/2017. Leve dilatación de la porción sinusal de la raíz aórtica. Ateromatosis aortocoronaria. Leve enfisema pulmonar.